Informe de TC de tórax
Hallazgos: Examen técnicamente adecuado, con buena opacificación de la arteria pulmonar y sus ramas. No se observan defectos de llene en el árbol arterial pulmonar compatibles con trombos. Abundantes placas ateromatosas calcificadas en arco aortico y aorta descendente. No se observan signos de estenosis, dilataciones aneurismáticas, ni flaps de disección. Tronco de la arteria pulmonar de 26 mm de diámetro. Cámaras cardiacas de tamaño conservado, con relación VD/VI < 1. Leve derrame pericárdico. Calcificaciones parietales de arterias coronarias. Como variante anatómica se observa emergencia de la arteria carotida izquierda desde el tronco arterial braquiocefalico derecho.. No se observan linfonodos mediastínicos aumentados de tamaño. Linfonodos prevasculares que miden hasta 7 mm de diámetro menor. Árbol traqueo-bronquial principal permeable. Múltiples pequeños nódulos pulmonares sólidos en ambos hemitórax, que miden menos de 4 mm, de aspecto indeterminado. Pequeñas atelectasias lineales subsegmentarias bibasales. Esqueleto torácico sin lesiones. Lesión quística de la cola del páncreas, de 25 mm, con pequeña calcificación en la periferia. Quistes hepáticos, de aspecto simple en los segmento II y V, que miden 14 y 18 mm respectivamente.
Impresión: Examen sin evidencias de tromboembolismo pulmonar. Múltiples pequeños nódulos pulmonares sólidos, de aspecto indeterminado. Pequeñas atelectasias lineales subsegmentarias bibasales. Ateromatosis aórtica y de arterias coronarias. Lesión quística de la cola del páncreas, que se sugiere estudiar dirigidamente con RM. Quistes hepáticos de aspecto simple,